Informe de TC de tórax

Hallazgos:
Examen técnicamente adecuado, con buena opacificación de la arteria pulmonar y sus ramas. No se observan defectos de llene en el árbol arterial pulmonar compatibles con trombos. Tronco de la arteria pulmonar de 20 mm de diámetro. Cámaras cardiacas de tamaño conservado, con relación VD/VI < 1. Grandes vasos mediastínicos de calibre y trayecto conservados. No se observan linfonodos mediastínicos mayores de 10 mm. Derrame pleural bilateral de menor cuantía y con densidad líquida, actualmente laminar a derecha y leve - moderado a izquierda. No se observa derrame pericárdico. Cánula de traqueostomía a 48 mm de la carina, bien posicionada. Árbol traqueo-bronquial principal permeable, con contenido líquido y burbujas proximal a la traqueostomía. No se han agregado focos de condensación. Significativa disminución de las atelectasias basales derechas, actualmente subsegmentarias. Atelectasia parcial del lóbulo inferior izquierdo, de similar magnitud. Esqueleto torácico sin lesiones traumáticas ni infiltrativas evidentes. Lesión de aspecto quístico, redondeada y bien delimitada paravertebral izquierda a la altura de T9, sin variaciones Catéter venoso epicutáneo derecho, con extremo distal en vena cava superior. Sonda enteral con extremo infradiafragmático.. Resto del estudio no muestra cambios significativos.

Impresión diagnóstica:
Examen sin evidencias de tromboembolismo pulmonar. Atelectasias bibasales de menor cuantía a derecha y similares a izquierda. Derrame pleural bilateral de menor cuantía, leve derecho y leve - moderado izquierdo.